Descripción de hallazgos: Vía aérea central permeable, con algunas secreciones en el lumen de la tráquea. Pulmones hipoinsuflados. Disminución de volumen del pulmón derecho. Extensas opacidades en vidrio esmerilado pulmonares bilaterales de predominio peribroncovascular, de distribución en parche, asociadas a algunos focos de relleno alveolar, especialmente en los lóbulos inferiores. Leve engrosamiento septal y del intersticio axial a derecha. Leve derrame pleural derecho. No se observa neumotórax. Grandes vasos mediastínicos y vasos pulmonares principales de distribución y calibre sin cambios. El tronco de la arteria pulmonar mide aproximadamente 35 mm. Corazón aumentado de tamaño. Se ha instalado prótesis valvular mitral y pulmonar. Escasa cantidad de líquido pericárdico. Linfonodos mediastínicos de tamaño normal. Hernia diafragmática posterior derecha con contenido adiposo. Sonda enteral con extremo infradiafragmático. Clips quirúrgicos en mediastino. Electrodos epicárdicos. Alambres de cerclaje esternales continuos, en estrecho contacto con el ventrículo derecho desde la 3ra a la 7ma asas.
Impresión: Opacidades en vidrio esmerilado y pequeños focos de relleno alveolar bilaterales que pudieran ser de naturaleza infecciosa y/o hemorrágica. Algunos signos de edema pulmonar derecho. Leve derrame pleural derecho. Cardiopatía congénita operada y anomalías congénitas vasculares sin cambios. Signos de hipertensión pulmonar.